Informe de TC de tórax

Antecedentes clínicos:
Neutropenia febril. Leucemia linfática crónica.

Hallazgos:
Tráquea y bronquios permeables. Engrosamiento bronquial bilateral. Focos de condensación de aspecto nodular bilaterales, el mayor de ellos en el lóbulo inferior derecho, rodeados de un tenue halo de vidrio esmerilado. Engrosamiento intersticial septal bilateral. No se observan derrame pleural. Aorta torácica de trayecto y calibre conservado. Extensas placas de calcio en la pared aórtica y en arterias coronarias. Corazón de tamaño normal. Disminución de la densidad sanguínea que sugiere anemia. No se observan adenopatías hiliares o mediastínicas. Estructura ósea sin lesiones destructivas o infiltrativas.

Impresión:
Focos de condensación de aspecto nodular bilaterales compatibles con un compromiso infeccioso, y que plantean el diagnóstico de una aspergilosis invasiva. Signos inflamatorios bronquiales. Aterosclerosis aórtica y coronaria.